TC de tórax
Hallazgos: Catéter venoso central yugular derecho con extremo distal en vena cava superior, persiste trombo no oclusivo en su trayecto cervical. Tubo traqueal bien posicionado. Pulmones poco insuflados, con respecto a estudio previo ha disminuido la densidad de los focos perihiliares de relleno alveolar. Persiste derrame pleural izquierdo de leve cuantía. Ganglio calcificado en hilio pulmonar derecho. Sonda enteral por esófago torácico con extremo distal dirigido hacia el abdomen. No se demostró derrame pericárdico. La arteria pulmonar tiene un calibre de 30 mm.
Impresión: Disminución de la densidad de las opacidades pulmonares bilaterales. Derrame pleural izquierdo sin cambios. Persiste trombo no oclusivo en torno al catéter yugular derecho.